TC de tórax
Hallazgos: Árbol traqueo bronquial principal permeable. Pulmones adecuadamente insuflados. No se observan focos de condensación. No se observan focos de condensación. Superficies pleurales y pericardio sin alteraciones. Grandes vasos mediastínicos de calibre y trayecto conservado. Reservorio de quimioterapia en hemitórax izquierdo, con catéter venoso central subclavio ipsilateral, con extremo distal en vena cava superior. Corazón de tamaño conservado. Linfonodos mediastínicos de tamaño conservado. Adenopatía hiliar derecha de 11 mm de diámetro (imagen 72). Adenopatía hiliar izquierda de 8 mm (imagen 65). Adenopatías axilares bilaterales, de hasta 15 mm a derecha y 16 mm a izquierda. Esqueleto torácico sin lesiones traumáticas ni sustitutivas.
Impresión: Adenopatías axilares bilaterales e hiliares.